Tomografía computada de tórax

Hallazgos. Tráquea y bronquios permeables. Engrosamiento bronquial, mayor en el lóbulo inferior izquierdo. Opacidades lineales irregulares bilaterales, de predominio periférico y en menor medida peribroncovascular, distribuidas principalmente en los lóbulos superiores y LM, con algunas áreas de respeto subpleural, asociado retículo intralobulillar y bronquiolectasias por tracción. En las regiones superiores de ambos pulmones se asocian algunas calcificaciones puntiformes periféricas. En el lóbulo inferior izquierdo y língula se observa aumento atenuación en vidrio esmerilado que predomina en las regiones posteriores en el lóbulo inferior. No se observan imágenes de condensación. Opacidad nodular de 5 mm en el segmento de la língula superior (imagen 151). No se observa derrame pleural ni pericardico. Grandes vasos mediastínicos de calibre y trayecto habitual. Ateromatosis calcificada aórtica, en el origen del tronco arterial braquiocefálico y de la carótida común izquierda y en la arteria coronaria izquierda. Corazón de tamaño normal. No se identifican adenopatías mediastínicas. Ganglios calcificados mediastínicos paratraqueales inferiores y paraaórtico de hasta 11 mm. Hemangiomas de columna dorsal. Dos lipomas de hasta 21 mm en la musculatura de la pared torácica anterior derecha.

Impresión:
Signos de enfermedad pulmonar intersticial inicial con elementos de fibrosis, inconsistente con UIP. Vidrio esmerilado basal izquierdo, que puede corresponder a imágenes residuales de su neumonía. Aterosclerosis aórtica y coronaria.